TC de tórax

Hallazgos:
Vía aérea principal permeable. No se observa focos de condensación. Persisten algunos nódulos pulmonares bilaterales, el mayor de 8 mm en segmento superior del LII, parcialmente calcificado, sin cambios significativos. No han aparecido nuevos nódulos. Bandas parenquimatosas basales de aspecto residual. Mínimo enfisema centrolobulillar bilateral. Grandes vasos mediastínicos de calibre conservado. Calcificaciones parietales aórticas y de troncos supraaórticos. Corazón de tamaño normal. Calcificaciones coronarias. Linfonodos mediastínicos de tamaño normal, algunos calcificados parcialmente. Esqueleto torácico sin lesiones destructivas. Incurvación escoliótica de columna dorsal inferior de convexidad izquierda. Tiroides aumentada de tamaño, con nódulos bilaterales.

Impresión diagnóstica:
Examen sin cambios significativos.